Tomografía computada de tórax
Descripción de hallazgos: Árbol traqueo bronquial principal permeable. Imagen nodular en lumen traqueal a derecha. Parénquima pulmonar con patrón reticular y vidrio esmerilado asociado a bronquiectasias por tracción, de predominio periférica, bilateral, mayor a derecha. Al comparar con el examen anterior han aumentado los signos de fibrosis y el reticulado. No se observan nódulos mayores de 3 mm. Superficies pleurales sin alteraciones. El tronco de la arterial pulmonar mide 43 mm. La aorta ascendente mide 40 mm y la descendente 35 mm. Calcificaciones parietales aórticas y coronarias. Corazón aumentado de tamaño. Pericardio sin alteraciones. Linfonodos mediastínicos de tamaño normal. Cambios degenerativos en columna dorsal.
Impresión diagnóstica: Fibrosis pulmonar con signos de progresión al comparar con examen anterior. Dilatación tronco arterial pulmonar. Leve dilatación de aorta ascendente. Ateromatosis cálcica aórtica y coronaria. Cardiomegalia.